Informe de TC de tórax
Descripción de hallazgos: Vía aérea principal permeable. No se observa imágenes de condensación. El nódulo sólido de márgenes especulados del segmento basal medial del lóbulo inferior derecho ha disminuido de tamaño, actualmente mide 18 mm de diámetro mayor (previo 21 mm). No han aparecido nuevos nódulos mayores de 5 mm. No se observa derrame pleural ni neumotórax. Grandes vasos mediastínicos de trayecto y calibre normales. Corazón de tamaño normal. Los linfonodos mediastínicos descritos en examen previo han disminuido de tamaño, a modo de ejemplo el linfonodo paratraqueal inferior derecho que previamente medía 13 mm en su eje menor actualmente mide 8 mm. Lesión focal ósea de patrón mixto en el sexto arco costal anterior derecho con mayor esclerosis en relación a control previo. Reservorio de quimioterapia en pared torácica anterior izquierda con catéter con extremo en vena cava superior.
Impresión diagnóstica: Nódulo pulmonar derecho neoplásico de leve menor tamaño que en examen previo. Linfonodos mediastínicos de menor tamaño que en estudio anterior. Lesión focal costal derecha de aspecto agresivo compatible o sugerente de implante secundario.